Descripción de hallazgos:
Árbol traqueo-bronquial principal permeable. No se observa focos de condensación ni nódulos pulmonares mayores de 4 mm. Bandas atelectásicas bibasales. Superficies pleurales y pericardio sin alteraciones. Corazón de tamaño normal. Grandes vasos mediastínicos de trayecto y calibre normales. No se observa linfonodos mediastínicos aumentados de tamaño. Esqueleto torácico sin lesiones traumáticas ni destructivas. Engrosamiento parietal concéntrico del esófago distal, con extensión al estómago, concordante con diagnóstico de referencia.

Impresión:
Sin evidencias de diseminación secundaria.